Tomografía computada de tórax
Hallazgos: Pulmones hipoinsuflados. Vía aérea principal permeable, con leve engrosamiento bronquial. Secreciones traqueobronquiales. Atelectasia cicatricial con bronquiectasias cilíndricas en los segmentos apical y posterior del LSD, superior del LID. En la región apical izquierda también se observa una banda cicatricial con calcificación en su espesor. Enfisema pulmonar paraseptal sustancial y centroacinar moderado, con bulas grandes y confluentes en los segmentos basales del lóbulo inferior derecho. No se observa imágenes de condensación ni nódulos sospechosos. No se identifica derrame pleural ni pericárdico. Corazón de tamaño normal. Ateromatosis cálcica de vasos coronarios. Grandes vasos mediastínicos permeables, de calibre normal. El tronco de la arteria pulmonar mide 25 mm. Ateromatosis calcificada aórtica y vasos supraaórticos, algunas placas gruesas y de morfología irregular. Adenopatías paratraqueal inferior izquierda e hiliar derecha de 11 mm. Esqueleto torácico sin lesiones traumáticas ni destructivas. Artropatía glenohumeral derecha con Riñón izquierdo con litiasis de aspecto coraliforme. Cicatrices renales bilaterales.
Impresión diagnóstica: Enfisema pulmonar moderado. Atelectasia parcial cicatricial parcial en ambos lóbulos superiores y del LID, asociado a bronquiectasias cilíndricas. Adenopatías mediastínica e hiliar derecha. Ateromatosis aortocoronaria y de vasos supraaórticos. Nefrolitiasis izquierda.